Informe de TC de tórax

Hallazgos:
Árbol tráqueo-bronquial principal permeable. Grandes vasos mediastínicos de trayecto y calibre normal. Se observa en mediastino anterior en directa relación con tejido tímico remanente, una masa lobulada de 40 mm x 24 mm de diámetro, que realza con el medio de contraste. No comprime ni invade estructuras vasculares. Pulmones bien insuflados, sin imágenes de condensación ni nódulos. No se observa derrame pleural. No se observa linfonodos mediastínicos aumentados de tamaño. Corazón de tamaño normal.

Impresión:
Masa sólida de mediastino anterior probablemente de origen tímico.